Hallazgos: Árbol traqueo-bronquial principal permeable. Pulmones adecuadamente insuflados. Neumomediastino que se extiende desde la región cervical alta por paratraqueal, en mediastino anterior y posterior, alcanzando la bifurcación de los bronquios lobares y el tercio distal del esófago. No se observan focos de condensación. No se observan nódulos mayores de 5 mm. No se observa derrame pleural ni neumotórax. Corazón de tamaño normal. No se observa derrame pericárdico. Grandes vasos mediastínicos de trayecto y calibre normales. Catéter venoso yugular derecho con extremo distal en vena cava superior. No se observa adenopatías hiliares ni mediastínicas. Esqueleto torácico sin evidencia lesión ósea traumática ni destructiva. Enfisema de partes blandas en la región cervical y pectoral izquierda.
Impresión diagnóstica: Extenso neumomediastino. Enfisema de partes blandas en la región cervical y pectoral izquierda.